Hallazgos: Árbol tráqueo-bronquial principal permeable. No se observa focos de condensación. Nódulo de 3 mm en segmento basal posterior del lóbulo inferior derecho. Quiste en la unión de los segmentos basal medial y basal posterior del lóbulo inferior derecho de 23 mm. No se observa derrame pleural ni neumotórax. No se observa linfonodos mediastínicos aumentados de tamaño. Corazón de tamaño normal. Grandes vasos mediastínicos permeables, de trayecto y calibre conservado.
Impresión: Pequeño nódulo basal derecho de aspecto radiológico indeterminado.